Tomografía computada de tórax

Hallazgos:
Árbol traqueobronquial principal permeable. No se identifican focos de condensación ni nódulos sospechosos. Banda atelectásica lingular inferior. Superficies pleurales sin alteraciones. Corazón de tamaño normal. Calcificaciones coronarias. Grandes vasos mediastínicos de calibre trayecto normal. Leve ateromatosis aórtica y de troncos supraaórticos. No se observan linfonodos mediastínicos o hiliares mayores 10 mm. Sin lesiones óseas de aspecto agresivo. Lesiones hepáticas hipodensas de aspecto quístico. Clips quirúrgicos en el lecho vesicular. Leve dilatación de la vía biliar extrahepática, mide 9 mm en el hilio, sin factor obstructivo evidente.

Impresión:
Ateromatosis aortocoronaria y de troncos supraaórticos.